TC de tórax
Descripción de hallazgos: Árbol traqueo-bronquial principal permeable. Bronquiectasia aislada en el segmento apicoposterior de lóbulo superior izquierdo. No se observan imágenes de condensación ni nódulos sospechosos. Superficie pleural y pericardio sin alteraciones. Grandes vasos mediastínicos de calibre y trayecto normales. Corazón de tamaño normal. No se observan adenopatías mediastínicas. Se identifican algunos linfonodos retrocrurales de hasta 5 mm. Esqueleto torácico sin lesiones de aspecto infiltrativo ni destructivo evidente. Pequeña hernia hiatal por deslizamiento.
Impresión: Examen sin evidencias de diseminación torácica. Hernia hiatal.